HALLAZGOS:
Pulmones hipoinsuflados. Examen técnicamente adecuado, con buena opacificación de la arteria pulmonar y sus ramas. No se observan defectos de llene en el árbol arterial pulmonar compatibles con trombos. Cardiomegalia, con aumento de tamaño del ventrículo izquierdo y biauricular. Relación VD/VI < 1. Leve derrame pericárdico. Ateromatosis coronaria. Leve dilatación de la arteria pulmonar, mide hasta 33 mm de diámetro. Ausencia de representación de la vena cava superior, asociado a múltiples colaterales de la pared torácica. Resto de los grandes vasos mediastínicos de calibre normal. Ateromatosis aórtica y de vasos supraaórticos. No se observan linfonodos mediastínicos aumentados de tamaño. Derrame pleural bilateral, moderado-severo a derecha y leve a izquierda, sin signos de loculación. Vía aérea principal permeable. Leve enfisema centroacinar y paraseptal. Nódulos centrolobulillares, algunos con morfología de "árbol en brote” en los lóbulos inferiores, de predominio a izquierda. Se aprecian además opacidades en vidrio esmerilado en los lóbulos superiores y pequeños focos de relleno alveolar peribroncovasculares en el segmento anteromedial del LII. Engrosamiento septal bilateral leve. Atelectasia subtotal del lóbulo inferior derecho, y parcial de los lóbulos inferiores y del inferior izquierdo. No se observan nódulos sospechosos. Esqueleto torácico sin traumáticas ni destructivas. Daño hepático crónico. Signos de nefropatía crónica bilateral. Divertículos colónicos, no complicados.

IMPRESIÓN:
Examen sin evidencia de tromboembolismo pulmonar. Signos de bronquiolitis infecciosa en los lóbulos inferiores. Ocupación del espacio aéreo en ambos campos pulmonares, que puede estar en el contexto de congestión pulmonar. Los hallazgos descritos presentan apariencia atípica para COVID-19. Atelectasia subtotal del lóbulo inferior derecho, y parcial del inferior contralateral y de los lóbulos superiores. Enfisema pulmonar leve. Derrame pleural bilateral, moderado-severo a derecha y leve a izquierda. Cardiomegalia. Leve derrame pericárdico. Trombosis crónica de la vena cava superior, con múltiples colaterales de la pared torácica. Leve dilatación de la arteria pulmonar, inespecífica. Ateromatosis aortocoronaria y de vasos supraaórticos.